Informe de TC de tórax
Hallazgos: Examen con artefacto de movimiento respiratorio que degrada la calidad de la imagen. Árbol traqueo-bronquial principal permeable. Engrosamiento parietal nodular difuso de la tráquea, con calcificaciones, respetando su pared posterior, que se extiende hacia los segmentos proximales de los bronquios principales. Tapones mucosos en los bronquios subsegmentarios basales del lóbulo inferior derechos. No se observa imágenes de condensación. No se observa nódulos de aspecto sospechoso. Superficies pleurales sin alteraciones, pericardio fino. Corazón de tamaño normal. Grandes vasos mediastínicos de trayecto y calibre conservados. Tenues placas de ateroma parcialmente calcificadas en aorta descendente. Linfonodos retropectorales y axilares bilaterales y subaórticos de hasta 26 mm en la región axilar izquierda. No se observa lesiones óseas traumáticas ni infiltrativas. En las imágenes del abdomen superior se evidencia múltiples linfonodos mesentéricos y retroperitoneales aumentados de tamaño, asociados a aumento de densidad del tejido adiposo de la raíz del mesenterio. Pequeño nódulo hipodenso renal izquierdo cortical de 7 mm.
Impresión: Adenopatías toracoabdominales y signos de paniculitis mesentérica, lo que puede estar en contexto de síndrome linfoproliferativo. Compromiso traqueobronquial nodular difuso, según lo descrito, de aspecto inflamatorio crónico. Considerar enfermedad granulomatosa y enfermedades por depósito. Ateromatosis cálcica aórtica.